TC DE TÓRAX
HALLAZGOS: Árbol traqueo-bronquial principal permeable. Moderado derrame pleural derecho asociado a foco de condensación atelectásico basal ipsilateral con disminución de volumen del LID. Leve derrame pleural basal izquierdo. Pequeño nódulo calcificado de 5 mm en el segmento posterior del lóbulo superior derecho. Moderado enfisema centrolobulillar y paraseptal bilateral, de predominio hacia los lóbulos superiores. Derrame pleural bilateral, de mayor cuantía a derecha. Superficie pericárdica sin alteraciones. Corazón de tamaño aumentado. Marcapaso bicameral aparentemente bien situado. Grandes vasos mediastínicos de trayecto normal. El tronco de la arteria pulmonar mide hasta 32 mm y la aorta ascendente 42 mm. Ateromatosis aorto-coronaria. No se observan linfonodos mediastínicos aumentados de tamaño. Fracturas antiguas del décimo y onceavo arcos posteriores derechos y del onceavo izquierdo. Incidentalmente se aprecian nódulos tiroideos bilaterales, hipodensos, el mayor de ellos a izquierda y mide 24 mm.
IMPRESIÓN DIAGNÓSTICA: Moderado derrame pleural derecho asociado a foco de condensación atelectásico ipsilateral con disminución de volumen del LID. Leve derrrame pleural basal izquierdo. Moderado enfisema pulmonar bilateral. Aumento del diámetro del tronco de la arteria pulmonar que puede estar en el contexto de hipertensión pulmonar. Ateromatosis aorto-coronaria. Fracturas antiguas costales bilaterales. Nódulos tiroideos bilaterales, se sugiere estudio dirigido con ecografía de tiroides.